TC de tórax
Descripción de hallazgos: Marcada disminución de la densidad y extensión de los focos parcheados de vidrio esmerilado y de condensación. Significativas resolución del engrosamiento septal apical bilateral, actualmente discreto. persiste el engrosamiento septal basal izquierdo. Opacidades nodulares sólidas en su sólidas bilaterales, sin cambios, compatibles con compromiso secundario. Resolución del derrame pleural bilateral leve. Han aparecido leve derrame pericárdico. Tronco de la arteria pulmonar dilatado, mide 31 mm, sin cambios. Resto de los grandes vasos mediastínicos de calibre conservado. Ateromatosis aórtica y de vasos supraaórticos. Reservorio de quimioterapia pectoral derecho, con extremo del catéter en aurícula derecha. Resolución del enfisema de partes blandas perirreservorio. Extensa lesión mamaria izquierda de aspecto neoplásico con engrosamiento cutáneo, múltiples nódulos satélites e infiltración axilar, sin cambios. Conglomerados adenopáticos hiliares e peribronquiales bilaterales. Adenopatías supraclavicular izquierda y axilares bilaterales. Pequeña hernia hiatal con ascenso del cardias. Se ha hecho evidente una lesión osteolítica, de aspecto permeativo, con compromiso cortical y elementos posteriores del cuerpo vertebral T7.
Impresión: Significativa disminución del engrosamiento septal y de las opacidades pulmonares en vidrio esmerilado y condensantes bilaterales, posiblemente en contexto congestivo. Resolución del derrame pleural bilateral. Leve derrame pericárdico. Lesión de aspecto agresivo del cuerpo vertebral T7. Resto del estudio sin variaciones significativas que consignar.